Tomografía computada de tórax
Hallazgos: Árbol tráqueo-bronquial principal permeable. Grandes vasos mediastínicos de trayecto y calibre normal. Pulmones hipoinsuflados. Derrame pleural derecho severo, con loculaciones en aspecto antero lateral asociado a la presencia de tabiques. Engrosamiento y realce pleural ipsilateral. Derrame izquierdo leve, sin realce pleural. Atelectasia pasiva de lóbulo inferior y parte del superior derechos. Parénquima pulmonar de limitada evaluación por atelectasias y artefacto de movimiento. Opacidades parcheadas centrales en vidrio esmerilado en LSI, que puede corresponder a foco de condensación inicial. No se observa linfonodos mediastínicos aumentados de tamaño. Corazón de tamaño normal.
Impresión: Derrame pleural derecho loculado, extensa atelectasia asociada. Opacidades peribronquiales a izquierda, probablemente de origen infeccioso.